Informe de TC de tórax

Descripción de hallazgos:
Árbol tráqueo-bronquial principal permeable. Grandes vasos mediastínicos de trayecto y calibre normal. Pulmones bien insuflados, sin imágenes de condensación. Se observan nódulos en los siguientes segmentos: Apical del LSD: 3 mm. Posterior del LSD: 4 mm. Posterior del LII: 5 mm. Anteromedial del LII: 4 mm. Superior del LII: 3 mm No se observa derrame pleural. No se observa linfonodos mediastínicos aumentados de tamaño. Corazón de tamaño normal. Derrame pericárico laminar

Impresión:
Pequeños nódulos bilaterales de naturaleza indeterminada.